TC de tórax
Hallazgos: Árbol traqueo-bronquial principal permeable. No se observan imágenes de condensación ni nódulos sospechosos. Superficies pleurales y pericardio sin alteraciones. Grandes vasos mediastínicos de calibre y trayecto normales. Corazón de tamaño normal. No se observan linfonodos hiliares ni mediastínicos aumentado de tamaño. Imagen esclerótica en pedículo derecho del cuerpo vertebral de T10, de márgenes nítidos y con densidad de 1100 UH, que no ha variado respecto estudio de octubre de 1018 y pudiera corresponder a un foco de enostosis. No se identifican otras lesiones traumáticas ni destructivas en esqueleto torácico. Reservorio de quimioterapia en la región pectoral derecha, con extremo distal del catéter en la unión cavo atrial.
Impresión: Examen sin evidencia de diseminación de primario conocido.